TC de tórax

Hallazgos:
Masa pulmonar izquierda que compromete los segmentos ápico-posterior, superior, anteromedial y posterior del lóbulo inferior, presenta realce heterogéneo, con centro hipodenso, mide 13 x 11 x 6 cm en sus diámetros mayores. Compromete los bronquios para los mismos segmentos y ramas de la arteria pulmonar para los segmentos superior y basales anteromedial y posterior del lóbulo inferior. También compromete una rama de la vena pulmonar inferior izquierda. Se observa engrosamiento septal en relación a la masa. No se observan imágenes de condensación. Atelectasia en banda de la língula. Moderado enfisema centrolobulillar y paraseptal bilateral. Focos de vidrio esmerilado en los segmentos basales del lóbulo inferior derecho. Superficies pleurales y pericardio sin alteraciones. Corazón de tamaño normal. Trombo en la rama basal posterior del LID Resto de los grandes vasos mediastínicos de trayecto y calibre normales. Severa ateromatosis aórtica y de los vasos supraaórticos, con oclusión de arteria subclavia izquierda. No se observan linfonodos mediastínicos aumentados de tamaño. Fractura por aplastamiento de T12.

Impresión diagnóstica:
Masa pulmonar izquierda, de aspecto neoplásico, que compromete los lóbulos superior e inferior, bronquios y vasos hiliares. TEP en la rama basal posterior del LID Atelectasias banda de la ínsula. Enfisema pulmonar bilateral. Focos de vidrio esmerilado en los segmentos basales del lóbulo inferior derecho. Severa ateromatosis aórtica y de los vasos supraaórticos, con oclusión de arteria subclavia izquierda.